Informe de TC de tórax
Descripción de hallazgos: Se obtiene contraste adecuado de la arteria pulmonar hasta el nivel segmentario. No se observa defectos de llene sugerente de trombo. El tronco de la arteria pulmonar se observa de calibre normal. No se observa imagen sugerente de disección aórtica. Cámaras cardíacas de tamaño dentro de rangos normales. En mediastino se observa un conglomerado de adenopatías subcarinales que se extienden hacia la región del hilio izquierdo, englobando las estructuras bronquiales del lobulo inferior y língula, los cuales se observan disminuidos de calibre. También provocan desplazamiento y disminución de calibre de las venas pulmonares superior e inferior izquierda. Linfonodo paratraqueal superior derecho discretamente aumentado de tamaño (13 mm.). Adenopatía paraesofágica superior derecha, de aproximadamente 14 mm, Bandas atelectásicas en ambos lóbulos inferiores. Se identifica varios nódulos pulmonares, el mayor de ellos a nivel del lóbulo medio de aproximadamente 6 mm. de diámetro. Vena cava y vasos supraaórtico sin alteraciones.
Impresión: Examen negativo para tromboembolismo pulmonar y síndrome aórtico agudo. Adenopatías hiliares y mediastínicas. Nódulos pulmonares bilaterales, posiblemente metástasis .